Tomografía computada de tórax

Hallazgos:
Árbol tráqueo-bronquial principal permeable. Nódulo completamente calcificado en el segmento superior del lobulo inferior izquierdo, de 3 mm de diámetro. Nódulo de 3 mm de diámetro en el segmento superior del lóbulo inferior derecho. Nódulo de 3,5 mm de diámetro en el segmento lateral del lobulo medio. Nódulo de 2 mm de diámetro en el segmento apical del lobulo superior derecho. Nódulo de 3,5 mm de diámetro, con atenuación en vidrio esmerilado en el segmento apical del lobulo superior derecho. Dos nodulos de 3 mm de diámetro en el segmento anterior del lobulo superior derecho. No se observa derrame pleural. Grandes vasos mediastínicos de trayecto y calibre normal. Calcificaciones parietales en el tronco arterial braquiocefálico derecho. No se observa linfonodos mediastínicos aumentados de tamaño. Densidades lineales en el lobulo medio y língula de aspecto residual Corazón de tamaño normal.

Impresión:
Pequeños nódulos pulmonares de naturaleza indeterminada sin cambios con respecto a examen previo. Granuloma calcificado en el lobulo inferior derecho. revis